TC de tórax
Hallazgos: Árbol tráqueo-bronquial principal permeable. Grandes vasos mediastínicos de trayecto y calibre normal. Pulmones bien insuflados, sin imágenes de condensación. Nódulo de 3 mm en el segmento apico posterior del lóbulo superior izquierdo No se observa derrame pleural. No se observa linfonodos mediastínicos aumentados de tamaño. Corazón de tamaño normal. Tiroides aumentada de tamaño, con imágenes hipodensas nodulares.
Impresión: Pequeño nódulo pulmonar de naturaleza indeterminada en el lóbulo superior izquierdo. Bocio nodular.